TC de tórax
Hallazgos: Árbol traqueo-bronquial principal permeable. No se observa imágenes de condensación ni nódulos sospechosos. Trazas de enfisema centrolobulillar. Muy pequeños nódulos centrolobulillares en vidrio esmerilado periféricos en los lóbulos superiores, posiblemente bronquiolitis respiratoria en relación con hábito tabáquico. Superficies pleurales y pericardio sin alteraciones. Grandes vasos mediastínicos de trayecto y calibre conservado. Prótesis mamaria izquierda. Tenues imágenes hipodensas en el cuerpo del esternón, inespecíficas. Leve acuñamiento y esclerosis de la plataforma superior de T12, con una imagen erosiva de márgenes escleróticos. Pequeños focos escleróticos en arcos costales. No se observaron adenopatías HALLAZGOS: Enfisema pulmonar. Alteraciones óseas descritas, inespecíficas, que se sugiere valorar en forma dirigida.